Tomografía computada de tórax
Hallazgos: Árbol traqueo-bronquial principal permeable. Imágenes fibrosas retractiles en segmento apical derecho.. No se observan focos de condensación. Atelectasia completa de ambos lóbulos inferiores y parte del lóbulo medio asociadas a derrame pleural bilateral de moderada a severa cuantía. Moderado derrame pericárdico. Corazón de tamaño normal. Grandes vasos mediastínicos de trayecto y calibre normales. Aorta ascendente mide 38 mm. Calcificaciones parietales en aorta torácica. Linfonodos calcificados hiliar izquierdo y traqueales inferiores. No se observan linfonodos mediastínicos aumentados de tamaño. Esqueleto torácico sin lesiones traumáticas ni destructivas. Imagen hipodensa en lóbulo hepático izquierdo de 33 mm descrita en estudios previos.
Impresión diagnóstica: Ateclectasia completa de ambos lóbulos inferiores y parte del lóbulo medio. Derrame pleural de severa cuantía. Derrame pericárdico de leve a moderada cuantía. Ateromatosis aórtica.